TC DE TÓRAX

HALLAZGOS:
Tráquea y bronquios permeables, de calibre normal. Traquea cervical de aspecto tomográfico conservado. Parénquima pulmonar sin focos de condensación ni nódulos sospechosos. Opacidades hipoventilatorias posteriores bilaterales. No se observa derrame pleural. Grandes vasos mediastino de trayecto y calibre conservado. Corazón de tamaño normal. No se observan linfonodos hiliares o mediastínicos aumentado de tamaño. Esófago de trayecto y calibre normal, sin engrosamientos o dilatación. No se observa la glándula tiroides.

IMPRESIÓN:
Examen sin hallazgos significativos.